Descripción de hallazgos: Vía aérea principal permeable. Leve engrosamiento bronquial bilateral. No se observan tapones mucosos. Pulmones sin imágenes de condensación o nódulos sospechosos. Las opacidades pulmonares visibles en estudio anterior de Enero ya no se observan. Superficies pleurales y pericárdica sin alteraciones. Corazón de tamaño normal. Grandes vasos mediastínicos de trayecto y calibre normales. El tronco de la arteria pulmonar mide 21 mm. y la aorta ascendente mide 21 mm. No se observan linfonodos mediastínicos patológicos. Esqueleto óseo sin lesiones destructivas.
Impresión: Leve engrosamiento bronquial, en el contexto de su enfermedad de base.